Informe de TC de tórax

Hallazgos:
La adenopatía supraclavicular derecha tiene un diámetro de 10 mm (en estudio previo medía 23 mm). La adenopatía prevascular adyacente al arco aórtico tiene un diámetro corto de 16 mm (en estudio previo medía 20 mm). Persiste engrosamiento de partes blandas en torno al bronquio derecho y la opacidad pulmonar aplanada del segmento anterior del LSD que debe corresponder a la lesión primaria. Sin variación significativa respecto a examen previo. Persisten focos de condensación en el segmento superior del LID y LSD, que han disminuido levemente. Las áreas de opacidad en vidrio esmerilado en estos segmentos han disminuido. No se observa aparición de nuevas lesiones pulmonares. Corazón de tamaño normal. Aorta y arteria pulmonar de calibre normal. Aumento de tamaño de la tiroides. Esqueleto torácico sin alteraciones significativas.

Impresión diagnóstica:
Control de neoplasia pulmonar avanzada, con diseminación nodal mediastínica y supraclavicular derecha, las que han disminuido de tamaño respecto a control previo. Focos de condensación en LID y LSD, con leve disminución respecto a examen previo. INFORME PACIENTE PROTOCOLO SEGUN RECIST LESIONES TARGET: Nº Órgano Subsitio Medidas (mm) 1 Supraclavicular Derecha 10 2 Mediastino Prevascular 16 Sumatoria Total 26 LESIONES NO TARGET: Nº Órgano Subsitio 1 Hilio Derecho Peribronquial Presente Ä 2 LSD Anterior Presente Ä LESIONES NUEVAS: No.